Informe de TC de tórax

Hallazgos:
Tráquea y bronquios principales permeables y de calibre normal. En el parénquima no se observan nódulos. Pequeño granuloma calcificado en el lóbulo superior izquierdo. Superficies pleurales normales. Grandes vasos de configuración y calibre conservado. Corazón de tamaño normal. No se observa linfonodos axilares o mediastínicos aumentados de tamaño.

Impresión:
Examen sin evidencias de diseminación secundaria intratorácica.